INFORME DE TC DE TÓRAX

HALLAZGOS:
Árbol traqueo-bronquial principal permeable. Clips quirúrgicos del bronquio del lóbulo inferior y signos de lobectomía inferior izquierda. No se observa imágenes de condensación ni nódulos sospechosos. Persiste engrosamiento difuso de la pleura anterior izquierda y posterior derecha, de aspecto residual, sin cambios. Pericardio sin alteraciones. Corazón de tamaño normal. Grandes vasos mediastínicos de trayecto y calibre conservados. Dilatación de arterias bronquiales. No se observa linfonodos mediastínicos aumentado de tamaño. Esqueleto torácico sin lesiones infiltrativas.

IMPRESIÓN:
Examen sin evidencia de recidiva o diseminación secundaria en el tórax.